TC de tórax
Descripción de hallazgos: Árbol traqueo-bronquial principal permeable. Pulmones adecuadamente insuflados, sin imágenes de condensación ni evidencias de enfermedad pulmonar intersticial. Remisión parcial de las opacidades centrolobulillares en los lóbulos superiores que sugieren compromiso inflamatorio de via aérea periférica. Superficies pleurales y pericardio sin alteraciones. Corazón de tamaño normal. Leve dilatación de la aorta ascendente. Restantes grandes vasos mediastínicos de calibre normal. Ateromatosis aórtica cálcica. Dilatación esofágica difusa. No se observan linfonodos mediastínicos aumentados de tamaño. Esqueleto torácico sin lesiones traumáticas ni infiltrativas evidentes.
Impresión diagnóstica: Ateromatosis aórtica cálcica. Dilatación esofágica .